Antecedentes clínicos:
LNH tratado. Se dispone examen previo de 11/07/17 para comparar.

Descripción de hallazgos:
Árbol traqueo-bronquial principal permeable. No se observa imágenes de condensación. Nódulos pulmonares calcificados de aspecto benigno (imágenes 30, 99, 139, 184), sin cambios significativos. Superficies pleurales y pericardio sin alteraciones. Corazón de tamaño normal. Vena yugular interna derecha disminuida de calibre con calcificaciones periféricas, compatible con trombosis crónica. El resto de los grandes vasos mediastínicos es de trayecto y calibre normales. Ateromatosis aortocoronaria y de vasos supraaórticos. No se observa linfonodos mediastínicos aumentado de tamaño. Esqueleto torácico sin lesiones traumáticas ni destructivas. Cambio degenerativos de la columna dorsal.

Impresión:
Control de linfoma no Hodgkin, sin evidencia de recurrencia torácica. Signo de trombosis crónica de la vena yugular interna derecha. Ateromatosis aortocoronaria y de vasos supraaórticos